TC de tórax

Descripción de hallazgos:
Vía aérea principal permeable. No se observan focos de condensación. Algunos nódulos pulmonares bilaterales menores de 4 mm. No se observa derrame pleural. Grandes vasos mediastínicos de calibre conservado, con placas de ateroma calcificadas parietales aórticas y en troncos supraaórticos. Corazón de tamaño normal. Calcificación en plano valvular mitral y en arterias coronarias. Algunos linfonodos mediastínicos y supraclaviculares de hasta 11 mm. Pequeña hernia hiatal por deslizamiento y pequeña hernia diafragmática posterior derecha con contenido adiposo. Aplastamiento de cuerpo vertebral T9.

Impresión:
Pequeños nódulos pulmonares bilaterales de naturaleza indeterminada. Ateromatosis cálcica aórtica, de tronco supraaórtico y arterias coronarias. Signos de valvulopatía mitral.